HALLAZGOS:
Árbol tráqueo bronquial principal permeables. No se observa focos de condensación. Atelectasias subsegmentarias bibasales. Pequeños nódulos pulmonares bilaterales, de hasta 4 mm. No se identifica derrame pleural. Corazón de tamaño conservado. Grandes vasos mediastínicos de trayecto conservado. Ateromatosis aórtica coronaria izquierda. No se observa linfonodos mediastínicos aumentados de tamaño. No se observa lesiones óseas traumáticas ni destructivas en esqueleto óseo torácico. Pequeños nódulos hipodensos tiroideos, algunos parcialmente calcificados.

IMPRESIÓN:
Pequeños nódulos pulmonares bilaterales, de naturaleza indeterminada. Ateromatosis aórtica y coronaria.